HALLAZGOS: Tráquea y bronquios principales permeables. En el parénquima pulmonar se observan múltiples focos de condensación panlobulares periféricos de predominio posterior y peribroncovasculares, asociado a vidrio esmerilado y bandas subpleurales, también de predominio periférico. No se identifican nódulos pulmonares. No se observa derrame pleural ni pericárdico. Corazón aumentado de tamaño. El tronco de arteria pulmonar se observa levemente aumentado de calibre de hasta 32 mm. Aorta de calibre conservado. Ateromatosis aórtica y de los vasos supraaórticos. No se identifican linfonodos mediastínicos aumentado de tamaño. Cambios degenerativos de la columna dorsal y cervical inferior. Como hallazgo accidental se observa marcada disminución de la densidad hepática de forma difusa.
IMPRESIÓN: Neumonía multifocal con patrón típico de COVID -19. Cardiomegalia. Leve dilatación del tronco de la arteria pulmonar, inespecífico. Ateromatosis aórtica y de los vasos supraaórticos. Esteatosis hepática.